Tomografía computada de tórax

Hallazgos:
Árbol traqueo-bronquial principal permeable.Tubo endotraqueal con su extremo a 19 mm de la carina. Foco de condensación -atelectasia del segmento superior de lóbulo inferior derecho. Extensa atelectasia de gran parte de ambos lóbulos inferiores y subsegmentarias del lóbulo medio y de la língula. Superficies pleurales y pericardio sin alteraciones. Corazón de tamaño normal. Grandes vasos mediastínicos de trayecto y calibre normales. No se observan linfonodos mediastínicos aumentados de tamaño. Esqueleto torácico sin lesiones traumáticas ni infiltrativas evidentes.

Impresión:
Foco de condensación - atelectasia de segmento superior de lóbulo inferior derecho. Atelectasia de gran parte de ambos lóbulos inferiores y subsegmentarias del lóbulo medio y de la língula.